Tomografía computada de tórax
Descripción de hallazgos: Vía aérea principal permeable. No se observa focos de condensación. Nódulos sólidos subpleurales en el lóbulo inferior izquierdo de 4 y 5 mm en el segmento basal lateral, sin cambios respecto de tomografía de abdomen de mayo de 2018. Otro pequeño nódulo subpleural de 4 mm en el segmento apicoposterior de lóbulo superior izquierdo. No se observa derrame pleural. Grandes vasos mediastínicos permeables y de calibre conservado. Corazón de tamaño normal. No se observa derrame pericárdico. No se observa adenopatías. No se identifica lesiones óseas traumáticas ni destructivas.
Impresión diagnóstica: Nódulos subpleurales izquierdos, los del lóbulo inferior estables.